Hallazgos: Tráquea y bronquios principales permeables. No se observa foco de condensación. Pequeños nódulos pulmonares periféricos de hasta 4 mm en segmento medial del LM (imagen 197), lingular inferior (Imagen 167) y segmento apical del lóbulo superior derecho (imagen 86), inespecíficos. No se observa nódulos sospechosos. No se observa derrame pleural ni neumotórax. Superficie pleural y pericárdica sin alteraciones. Grandes vasos mediastínicos de grosor y calibre normal. Corazón de tamaño normal. No se observa linfonodos mediastínicos, hiliares ni axilares aumentados de tamaño. No se observa lesiones óseas infiltrativas ni traumáticas.
Impresión diagnóstica: Sin hallazgos de significado patológico.